Informe de TC de tórax

Hallazgos:
Vía aérea principal permeable y de calibre normal. Focos de condensación periféricos peribroncovasculares en todos los lóbulos, con predominio en la regiones medias y superiores, con algunas imágenes nodulares en halo reverso y condensaciones perilobulillares, acompañandas de bandas parenquimatosas paralelas a la superficie pleural y escaso vidrio esmerilado parcheado. No se observa derrame pleural ni neumotórax. Grandes vasos mediastínicos permeables y de calibre normal. Placas de ateroma parietales aórticas. Arteria subclavia derecha aberrante, como variante anatómica. Corazón de tamaño normal, no se observa derrame pericárdico. Pequeña hernia hiatal por deslizamiento. Linfonodos mediastínicos menores de 10 milímetros. Densa calcificación mamaria izquierda. Sin lesiones óseas de carácter agresivo.

Impresión:
Condensaciones multifocales, que, por sus características, son compatibles con neumonía organizada. Ateromatosis aórtica.